Hallazgos:
Árbol traqueo-bronquial principal permeable. Pulmones adecuadamente insuflados. Tenue densidad en vidrio esmerilado peribroncovascular en el segmento basal anterior derecho. Atelectasias subsegmentarias basales bilaterales. Nódulo sólido, ovalado, de 5 mm, adyacente a la cisura menor, compatible con un linonodo. Superficies pleurales y pericardio sin alteraciones. Corazón de tamaño normal. Grandes vasos mediastínicos de trayecto y calibre normales. No se observan linfonodos mediastínicos aumentados de tamaño. Esqueleto torácico sin lesiones.

Impresión diagnóstica:
Tenue densidad focal en vidrio esmerilado basal derecha, puede corresponder aun foco inflamatorio - infeccioso, o fenómenos hipoventilatorios.